Descripción de hallazgos:
Árbol traqueo-bronquial principal permeable. Pulmones adecuadamente insuflados, sin foco de condensación ni nódulos sospechosos. Atelectasia subsegmentaria del lóbulo medio. No se observa derrame pleural. Corazón de tamaño normal. Pericardio sin alteraciones. Grandes vasos mediastínicos de trayecto y calibre normales. No se observa linfonodos mediastínicos aumentados de tamaño. Esqueleto torácico sin evidencia de lesiones traumáticas ni destructivas. Algunos focos de enostosis, el más evidente en el quinto arco costal derecho. Mínimos cambios degenerativos de la columna dorsal. Nódulos tiroideos bilaterales, el de mayor tamaño de 10 mm a izquierda. Hernia de Bochdalek contenido adiposo posterior izquierda.

Impresión diagnóstica:
Nódulos tiroideos bilaterales.